Hallazgos:
Artefacto de movimiento respiratorio y adquisición en espiración lo que limita la evaluación. Árbol tráqueo bronquial principal permeable. Extensos focos de condensación bibasales mayor a derecha. Opacidades en vidrio esmerilado distribuidas predominantemente en la língula y lóbulo superior derecho donde tienen a confluir, probablemente de naturaleza inflamatoria. Derrame pleural bilateral, con signos de loculación a izquierda. Grandes vasos mediastínicos de trayecto y calibre normal. Linfonodos mediastínicos de tamaño normal, algunos calcificados. Corazón de tamaño normal, no se identifica derrame pericárdico. Catéter venoso central yugular izquierdo con extremo en aurícula derecha. Sonda enteral con extremo en estómago. Dispositivos de fijación de la columna dorso lumbar y canastillo metálico lumbar alto.

Impresión:
Condensación atelectásica bibasal. Derrame pleural bilateral, loculado a izquierda. Múltiples opacidades en vidrio esmerilado bilateral, posiblemente de naturaleza inflamatoria.